Informe de TC de tórax
Descripción de hallazgos: Adecuado contraste de la arteria pulmonar y sus ramas. No se observa defectos de llene sugerentes de trombos. Tronco de la arteria pulmonar de calibre normal, mide 26 mm. Corazón aumentado de tamaño por dilatación de las cámaras izquierdas. Calcificación del anillo mitral y arterias coronarias. No se observa derrame pericárdico. Aorta torácica permeable y de de calibre conservado. Calcificaciones parietales aórticas y en troncos supraaórticos. No se observa derrame pleural ni adenopatías. Algunos linfonodos calcificados mediastínicos e hiliares derechos. Vía aérea principal permeable. No se observa focos de condensación ni nódulos pulmonares de carácter sospechoso. Bandas atelectásicas bibasales. Esqueleto torácico sin lesiones de aspecto agresivo. Secuelas de fracturas costales anteriores. Cálculo calcificado en el lumen vesicular.
Impresión: Sin evidencia de tromboembolismo pulmonar. Dilatación de cámaras cardíacas izquierdas. Ateromatosis aortocoronaria. Colelitiasis.